TC de tórax

Descripción de hallazgos:
Traquea y bronquios permeables y de calibre normal. Ascenso del hemidiafragma derecho. Condensación y disminución de volumen del lóbulo inferior por atelectasia pasiva. En el parénquima se observan varios nódulos pulmonares bilaterales con tamaños que varían entre 4 y 12 mm., algunos de ellos bien definidos y otros parcialmente delimitados, con morfología ovalada o triangular. Bandas atelectásicas bilaterales. Superficies pleurales normales. Grandes vasos de trayecto y calibre normal. Corazón de tamaño normal. No se observa derrame pericárdico. Linfonodos mediastínicos sin alteración.

Impresión:
Nódulos pulmonares bilaterales de naturaleza indeterminada. Posiblemente corresponde a un proceso inflamatorio- infeccioso pulmonar, dado que no estaban presentes en Tomografía previa de Noviembre. Exclusivamente con las características tomográficas de los nódulos, no se puede definir su etiología.